Tomografía computada de tórax
Hallazgos: Artefactos de movimiento. Imágenes de condensación con retracción en el segmento apicoposterior del LSI y superior del inferior izquierdo, con dilatacion y distorsión de estructuras bronquiales. Áreas de vidrio esmerilado bilaterales asociado a engrosamiento septal y varios nódulos pulmonares bilaterales de distintos tamaños, con aspecto de implantes secundarios. Árbol tráqueo-bronquial principal permeable. Grandes vasos mediastínicos de trayecto y calibre normal. Leve derrame pleural. No se observa linfonodos mediastínicos aumentados de tamaño. Adenopatia axilar derecha de 21 mm. Nodulos subcutaneos en la region preesternal y en la pared dorsal izquierda de aproximadamente 1 a 1,5 cm, Corazón de tamaño normal. Múltiples lesiones líticas y osteoblásticas en los cuerpos vertebrales dorsolumbares.
Impresión: Enfermedad metastásica pulmonar y ósea de primario conocido. Derrame pleural bilateral. Las lesiones del lobulo superior izquierdo y segmento superior del lobulo inferior izquierdo pueden corresponder a secuelas de neumonitis actinica.